Informe de TC de tórax

Descripción de hallazgos:
Árbol traqueo-bronquial principal permeable, con algunos tapones mucosos en la vía aérea distal de lóbulos inferiores. Focos de condensación-atelectasia en ambos lóbulos inferiores mayor a derecha con disminución de volumen secundaria. Pequeña atelectasia en língula. No se identifican nódulos sospechosos. Mínimo derrame pleural bilateral. No se identifica neumotórax. Corazón de tamaño normal. No se identifica derrame pericárdico. Grandes vasos mediastínicos de trayecto y calibre normales. Mínima ateromatosis aórtica parcialmente calcificada. No se observan linfonodos mediastínicos aumentados de tamaño. No se identifican lesiones óseas traumáticas ni destructivas.

Impresión diagnóstica:
Examen sin evidencia de diseminación torácica de su patología de base. Pequeños focos de condensación y atelectasia en ambos lóbulos inferiores, mayor a derecha. Mínimo derrame pleural bilateral. Leve ateromatosis aórtica.